Tomografía computada de tórax
Hallazgos: Tráquea y bronquios principales permeables. 3 nódulos sólidos en lóbulos inferiores descritos en examen previo, sin cambios. Han aparecido múltiples focos parcheados en vidrio esmerilado los lóbulos superior e inferior izquierdos, sugerentes de focos de bronquiolitis inflamatorio infecciosa. Opacidad mal definida en el segmento basal laterla del LII que puede corresponder a un foco de condensación inicial. Vasos mediastínicos de trayecto y calibre normal, permeables. Cambios postquirúgicos de esofagectomía con ascenso gástrico a mediastino medio y anastomosis esófago gástrica amplia sin signos de deshicencia. El estómago ascendido y el remanente distal del esófago se encuentran dilatados, con contenido intraluminal. Leve a moderado derrame pleuralderecho con signos de loculación. No se observa neumotórax. Corazón de tamaño normal. Leve derrame pericárdico. No se observan linfonodos mediastínicos aumentados de tamaño. Se ha resuelto el neumoperitoneo residual visto en examen previo.
Impresión diagnóstica: Cambios postquirúgicos de esofagectomía con ascenso gástrico a mediastino medio y anastomosis esófago gástrica amplia sin signos de deshicencia. Focos parcheados en vidrio esmerilado en el pulmón izquierdo, sugerentes de focos de bronquiolitis inflamatorio infecciosa. Opacidad mal definida en el segmento basal lateral del LII sugerente de un foco de condensación inicial. Leve a moderado derrame pleural derecho con signos de loculación. Nódulos pulmonares bilaterales sin cambios.